HALLAZGOS: Aorta torácica permeable, de trayecto y calibre normal. No se observa aneurismas, disecciones, trombos intramurales ni signos de sangrado activo. Normal nacimiento de troncos supraaórticos, los cuales se encuentran permeables. No se identifica dilatación de arterias bronquiales. Tronco de la arteria pulmonar mide 26 mm, sin trombos en sus ramas principales. Corazón de tamaño normal, no se observa derrame pericárdico. Leve derrame pleural izquierdo, ya no se visualiza bolsillo en la cisura mayor. Derrame pleural laminar derecho. Vía aérea principal permeable. Algunas secreciones traqueales y en bronquios fuentes. Tubo traqueal con extremo distal a 20 mm de la carina. Persisten las atelectasias completa del lóbulo inferior izquierdo y parcial del lóbulo inferior derecho. No han aparecido focos de condensación. No se observa linfonodos mayores de 10 mm.. Catéter central derecho con extremo distal en vena cava superior. Se ha instalado una sonda enteral con extremo distal infradiafragmático.
IMPRESIÓN DIAGNÓSTICA: Estudio vascular sin hallazgos patológicos. Atelectasia completa del lóbulo inferior izquierdo y parcial del lóbulo inferior derecho. Derrame pleural izquierdo leve, de menor cuantía y laminar derecho.